Informe de TC de tórax
Hallazgos: Tráquea y bronquios de calibre normal, permeables. No se identifica nódulos pulmonares ni áreas de condensación. Bulla subpleural de 18 mm en lóbulo medio. No hay evidencias de derrame pleural. Corazón tamaño normal, con aumento de grosor de las paredes del VI. Arteria pulmonar de calibre conservado. Aorta de calibre y trayecto normales, con placas de ateroma calcificadas en las paredes. No se identifica adenopatías en mediastino. No se identifica lesiones óseas destructivas. Cambios degenerativos en columna vertebral, especialmente en la porción cervical, con listesis de algunas vértebras. Glándula tiroides pequeña, con un nódulo infratiroideo izquierdo de 5 mm.
Impresión: Examen sin evidencias de diseminación al tórax. Ateromatosis aórtica.